TC DE TÓRAX

HALLAZGOS:
Todos los nódulos que se observaban en el lóbulo medio fueron resecado. Persisten los numerosos nódulos bilaterales, el mayor de ellos ubicado en el lóbulo medio de 9 mm., que no varían al comparar con estudio anterior del 21 de Enero. No han aparecido otros nódulos. No se observan focos de condensación. Cambios post quirúrgicos en el lóbulo medio. Leve enfisema pulmonar. La aorta ascendente mide 34 mm. y la descendente 24 mm. La arteria pulmonar principal mide 32 mm. Corazón de tamaño normal. Engrosamiento pleural derecho residual post-operatorio. Linfonodos hiliares y mediastínicos sin alteración.

IMPRESIÓN DIAGNÓSTICA:
· Ca de mama operado. Post operatorio de metástasis pulmonares. · Nódulos pulmonares sin cambios al comparar con estudio anterior. · Leve aumento de calibre de la arteria pulmonar.